Informe de TC de tórax

Hallazgos:
Árbol traqueo-bronquial principal permeable. No se observa focos de condensación ni nódulos sospechosos. Atelectasias subsegmentarias lingular y bibasales, mayor a izquierda. Progresión en número y tamaño del engrosamiento nodular pleural izquierdo, que en su aspecto más inferior contacta el esófago y pericardio, sin un claro plano de clivaje. Algunos de los nódulos pleurales persisten con centro hipodenso. Leve derrame pleural izquierdo, de mayor magnitud que en estudio previo. No se observa derrame ni engrosamientos pleurales a derecha. Corazón de tamaño normal. Tenue calcificación de la válvula aórtica. Grandes vasos mediastínicos de trayecto conservado. Placas hipodensas parietales en aorta descendente, sin cambios. Linfonodos mediastínicos de hasta 10 mm en la región subaórtica y pequeños linfonodos hiliares izquierdos, sin cambios. No se observa adenopatías cervicales inferiores o axilares. No se identifica lesiones óseas traumáticas ni infiltrativas evidentes. Leve aumento del tamaño del bazo, mide 12,88 cm de longitud.

Impresión:
Engrosamiento nodular pleural izquierdo de mayor tamaño y extensión que en examen previo. Leve derrame pleural izquierdo, de mayor magnitud que en estudio previo. Leve esplenomegalia.